TOMOGRAFÍA COMPUTADA DE TÓRAX
DESCRIPCIÓN DE HALLAZGOS: Tubo endotraqueal con su extremo distal a 1,5 cm de la carina. Dilatación del tronco de la arteria pulmonar (3,4 cm). Septos engrosados y vidrio esmerilado en ambos pulmones, particularmente en los lobulos superiores, posiblemente por congestión pulmonar. Focos de condensación en ambos lobulos inferiores. No es posible precisar si corresponder a atelectasia o focos neumónicos. Derrame pleural bilateral de leve cuantía. Linea venosa en aurícula derecha. Sonda transesofágica avanzada hasta abdomen.Su extremo distal no es visible . Aorta de trayecto y calibre normal. No se observa linfonodos mediastínicos aumentados de tamaño. Discreto aumento de tamaño de las camaras cardiacas. No se observa derrame pericardico.